Tomografía computada de tórax
Hallazgos: Vía aérea principal permeable. Pulmones poco insuflados. No se identifican focos de condensación ni nódulos sospechosos. Atelectasias subsegmentarias bibasales y en el aspecto posterior del lóbulo superior derecho. No se identifica derrame pleural ni pericárdico significativos. Pequeñas adenopatías hiliar y peribronquial derecha de 12mm y 10 mm respectivamente. Pequeñas adenopatías periesofágicas de hasta 7 mm. Grandes vasos mediastínicos de trayecto y calibre normal. Tenues calcificaciones parietales aórticas y en arteria subclavia derecha. Corazón de tamaño normal. Esqueleto torácico sin lesiones agresivas evidentes. Fracturas costales del 3° y 4° arco costal anterior derecho y del 5º, 6º y 7º arco costal posterior derecho, con signos de consolidación. Fracturas costales de los arcos laterales 8° y 9°de aspecto más reciente.
Impresión: Pequeñas adenopatías hiliares derechas, inespecíficas. Fracturas costales derechas.